Hallazgos:
Se logra adecuada opacificación de la arteria pulmonar, la que se observa aumentada de calibre. Mide 40mm a nivel de su tronco principal. Se observa defectos de llene hipodensos compatibles con trombos, en el origen de las ramas segmentarias a izquierda, los que se extienden por las ramas para el lóbulo superior y la língula. Otros defectos de llene se observan en la rama para el lóbulo medio. Linfonodos mediastínicos dentro de tamaño normal. Traquea y bronquios principales permeables. Tubo endotraqueal en situación baja, a 15mm de la carina. Neumotórax a derecha. Tubo pleural que ingresa por el flanco derecho y se dirige hacia el aspecto anterior y basal. Enfisema subcutáneo en relación al sitio de ingreso del tubo. Pulmones hipoinsuflados. Derrame pleural bilateral, mayor a derecha, con atelectasia en la base izquierda y el lóbulo inferior derecho. Cardiomegalia, con derrame pericárdico. La relación entre ventrículo derecho/ventrículo izquierdo es mayor a 1. Cerclaje esternal metálico, con cambios de aspecto postquirurgico.

Impresión diagnóstica:
Tromboembolismo pulmonar bilateral segun lo descrito, con signos de hipertension pulmonar y sobrecarga ventricular derecha. Neumotórax laminar residual a derecha, con tubo de drenaje pleural. Cardiomegalia y derrame pericárdico de leve-moderada cuantia. Derrame pleural bilateral, asociado a atelectasia basal izquierda y del lóbulo inferior derecho. Tubo endotraqueal en situación baja.